TOMOGRAFÍA COMPUTADA DE TÓRAX

HALLAZGOS:
Árbol traqueobronquial principal permeable. No se observan imágenes de condensación. Nódulo sólido de 3 mm adosado a la pleura en el segmento posterior del LSD (imagen 74), inespecífico. Superficies pleurales y pericardio sin alteraciones. Corazón de tamaño normal. Grandes vasos mediastínicos de calibre y trayecto normales. No se observan linfonodos mediastínicos aumentados de tamaño. No se observan lesiones óseas traumáticas ni destructivas en el esqueleto toráxico.

IMPRESIÓN:
Nódulo sólido adosado en el LSD, inespecífico.